Informe de TC de tórax
Descripción de hallazgos: Tráquea y bronquios principales permeables. Pulmones adecuadamente insuflados, sin imágenes de condensación. Nódulo de 3mm en lóbulo superior izquierdo (imagen 109). Nódulo de 4 mm en lóbulo inferior izquierdo (imagen 204). Superficies pleurales, pericardio sin alteraciones. Banda lineal en la base pulmonar izquierda. Corazón y vasos del mediastino de calibre y trayecto normal, linfoadenopatías paraaórticas y retro esofágicas bajas de hasta 10 mm. No observo lesiones óseas destructivas.
Impresión diagnóstica: Pequeños nódulos pulmonares de naturaleza indeterminada. Adenopatías mediastínicas bajas.